Hallazgos: Tráquea y bronquio fuente izquierdo permeable. La masa sólida del lóbulo superior derecho en control, se observa de mayor tamaño, mide 87 x 57 x 77 mm. en sus diámetros antero-posterior, transverso y longitudinal respectivamente, de bordes espiculados, con calcificaciones punteadas, extendiéndose hasta contactar la pleura mediastínica por su aspecto medial y anterior, determina disminución de calibre del bronquio fuente derecho y oclusión del bronquio para el segmento apical y anterior, produciendo atelectasia de estos, comprime el bronquio para el segmento posterior del LSD, y contacta el bronquio para en el lóbulo medio. Pequeños nódulos calcificados menores de 3 mm bilaterales sin cambios. No se identifican nuevos nódulos pulmonares. Enfisema paraseptal y centrolobulillar, sin cambios. Pericardio sin alteraciones. No se identifica derrame pleural. Corazón de tamaño normal. Calcificaciones en arterias coronarias. Grandes vasos mediastínicos de calibre y trayecto normales. Ateromatosis de aorta y de vasos supraaórticos. Adenopatia paratraqueal derecha vista en estudios previos actualmente mide 20 mm, previamente 19 mm. Adenopatía subcarinal de hasta 14 mm. e hiliar derecha de hasta 12 mm. Adenopatías cervicales inferiores derechas de hasta 19 mm. Esqueleto torácico sin lesiones infiltrativas. Secuelas de fracturas costales bilaterales. Reservorio de quimioterapia en el hemitórax derecho con catéter con extremo distal en aurícula derecha.
Impresión: Neoplasia del lóbulo superior derecho en control, de mayor tamaño y extensión que en estudio previo, con aumento de las adenopatías hiliares mediastínicas y cervicales a derecha. Enfisema pulmonar sin cambios. Ateromatosis aórtica, coronaria y de vasos supraaórticos.